Descripción de hallazgos: Tráquea y bronquios principales permeables. Acentuada alteración de la arquitectura pulmonar caracterizada por destrucción cavitaria de lóbulos superiores con retracción de estos, y presencia de una imagen lobulada con densidad de partes blandas en el interior de una de las cavidades en el vértice pulmonar izquierdo, con aspecto de micetoma. Bronquiectasias cilíndricas de predominio en lóbulo medio y língula. Opacidades nodulares de relleno alveolar en el lóbulo inferior derecho (imagen 145) y en el lóbulo inferior izquierdo (imagen 192). Corazón y grandes vasos mediastino de calibre conservado, moderada calcificación aórtica y coronaria. Dilatación difusa del esófago torácico. No observo evidencias de adenopatías en el mediastino. No hay derrames pleural, ni pericárdico.
Impresión diagnóstica: No se demostró diseminación torácica. Destrucción cavitaria de lóbulos superiores, asociado a bronquiectasias de predominio en língula y lóbulo medio, plantean descartar infección crónica por micobacteria atípica. Focos nodulares de consolidación en lóbulos inferiores, posiblemente de naturaleza inflamatoria infecciosa. Imagen de un micetoma en una de las cavidades a nivel del vértice pulmonar izquierdo.